Hallazgos: Los nódulos pulmonares visualizados en el pulmón derecho no presentan cambios al comparar con estudio previo. No han aparecido otros nódulos. No se observan focos de condensación. Grandes vasos de configuración y calibre normal. Ateromatosis aórtica. Corazón de tamaño conservado. No se observa linfonodos hiliares o mediastínicos aumentados de tamaño.
Impresión diagnóstica: Pequeños nódulos pulmonares sin cambios al comparar con estudio previo.